Informe de TC de tórax
Hallazgos: Se ha retirado el tubo traqueal. Tráquea con cambios post quirúrgicos, con anastomosis término-terminal infra cricoidea. En este control se observa disminución de los cambios edematosos en relación a la fascia cervical, plano muscular y celular subcutáneo adyacentes. Estenosis traqueal infracricoides, aproximadamente a nivel de la unión de los tercios superior-medio, de 17 mm de extensión x un calibre mínimo de 12 x 6 mm en sus ejes anteroposterior y transverso. En este estudio no se objetiva oclusión de la vía aérea en adquisición en espiración. Hacia distal la vía aérea es permeable, de calibre normal y con leve engrosamiento parietal traqueal. Escasas burbujas de gas en las partes blandas cervicales inferiores. No se observa neumomediastino. Persistencia del patrón pulmonar intersticial ya conocido y que se caracteriza por la presencia de retículo y bronquiolectasias periféricas y vidrio esmerilado. No se aprecian panalización. Actualmente se observa una significativa mayor insuflación pulmonar, disminución de las opacidades en vidrio esmerilado y resolución de los focos de relleno. Estos cambios, también podrían estar determinados por las características técnicas distintas de la imagen entre ambos estudios (mejor insuflación y ausencia de artefacto de movimiento en este control). No se identifican focos de condensación ni nódulos sospechosos. Atelectasias subsegmentarias asociadas a bronquiectasias en el segmento medial del lóbulo medio, sin cambios. No se observa derrame pleural ni pericárdico. Corazón de tamaño normal, con calcificaciones en vasos coronarios. Aorta torácica de calibre normal. Leve ateromatosis cálcica en arco aórtico. Tronco de la arteria pulmonar levemente dilatado, mide 30 mm. Linfonodos mediastínicos e hiliares de tamaño conservado. Fracturas parcialmente consolidadas de los arcos anteriores de la cuarta a la séptima costillas derechas y del tercio medio del cuerpo esternal. Se han retirado el catéter venoso central izquierdo y la sonda de alimentación.
Impresión: Disminución del calibre traqueal en su tercio superior-medio, sin colapso espiratorio y que no varía significativamente con espiración - espiración. Patrón pulmonar intersticial difuso con incipientes elementos de fibrosis e inespecífico, que impresiona estable. Fracturas parcialmente consolidadas costales derechas y esternal. Leve enfisema de las partes blandas cervical. Resto del estudio sin cambios.